DESCRIPCIÓN DE HALLAZGOS: Árbol traqueo-bronquial principal permeable. No se observa nódulos sospechosos. Nódulos calcificados bilaterales menores de 3 mm, benignos, sin cambios. Enfisema pulmonar bilateral de predominio paraseptal. Bronquectasias y bronquiolectasias por tracción asociadas a retículo de predominio periférico, con gradiente craneocaudal y áreas de panalización en el lóbulo medio y en la língula, de mayor cuantía en todos los segmentos evaluados. Se han agregado extensos focos de vidrio esmerilado bilaterales. Superficies pleurales y pericardio sin alteraciones. No se observa derrame. Corazón de tamaño normal. Aorta ascendente y aorta descendente proximal mide aumentadas de calibre. Tronco de la arteria pulmonar mide 33 mm. Ateromatosis cálcica aortica y coronaria. No se observa linfonodos mediastínicos aumentados de tamaño. Esqueleto torácico sin lesiones traumáticas ni infiltrativas evidentes. Foco de enostosis cabeza humeral izquierda.
IMPRESIÓN DIAGNÓSTICA: Enfisema y signos de enfermedad pulmonar intersticial fibrosante. Focos de vidrio esmerilado bilaterales pueden corresponder a proceso inflamatorio - infeccioso sobreagregado o exacerbación. Aorta dilatada. Ateromatosis cálcica aortocoronaria. Leve dilatación del tronco de la arteria pulmonar.